TOMOGRAFÍA COMPUTADA DE TÓRAX
HALLAZGOS: Aorta torácica de trayecto y calibre normal. Mide aproximadamente 30 mm segmento ascendente y 20 mm segmento descendente. Calcificación parietal moderada de la raíz aórtica, la aorta ascendente tubular no presenta calcificación significativa. En arco aórtico , troncos supraaórticos y aorta descendente presenta calcificación leve. Calcificación severa de los tres vasos coronarios. Árbol traqueo- bronquial principal permeable. No se observa focos de condensación ni nódulos sospechosos. Superficies pleurales y pericardio sin alteraciones. Corazón de tamaño normal. El tronco de la arteria pulmonar de calibre normal, mide 23 mm. No se observa linfonodos mediastínicos aumentados de tamaño. Esqueleto torácico sin lesiones traumáticas ni destructivas. No se observa contacto de la cara posterior del esternón con estructuras cardíacas o vasculares mayores del mediastino.
IMPRESIÓN DIAGNÓSTICA: Ateromatosis cálcica aortocoronaria y de vasos supraaórticos, según lo descrito.